TC DE TÓRAX
HALLAZGOS: Árbol traqueo-bronquial principal permeable. Aumento atenuación en vidrio esmerilado bilateral de distribución parcheada, con en el patrón de atenuación en mosaico que se hacen probable con heces en espiración. Se asocia a opacidades lineales irregulares de predominio periférico en los lóbulos superiores. Engrosamiento y leve dilatación bronquial central arrosariada, asociado a algunas bronquiectasias periféricas. Focos de impactación mucosa periférica escasos. En el lóbulo medio y parte del lóbulo superior se observan nódulos centrolobulillares, algunos agrupados y otros con morfología de árbol en brotes. No se observan imágenes de condensación, nódulos sospechosos ni panalización. Se observan 2 imágenes quísticas de paredes finas y homogéneas, el mayor de 11 mm de diámetro en el segmento apical del LSD. La otra se encuentra en el LM (imagen 77) Superficies pleurales y pericardio sin alteraciones. Corazón de tamaño normal. Grandes vasos mediastínicos de trayecto y calibre normales. Placas de ateroma de la pared aórtica. Linfonodos cerebelo mediastínicos e hiliares levemente aumentado de tamaño. Esqueleto torácico sin lesiones traumáticas ni infiltrativas evidentes. Nódulo cutáneo dorsal izquierdo.
IMPRESIÓN DIAGNÓSTICA: Compromiso inflamatorio bronquial con bronquiectasias, signos de atrapamiento aéreo y hallazgos de leve fibrosis. El extenso vidrio esmerilado bilateral asociado a un patrón reticular en lóbulos superiores y atrapamiento aéreo plantea la posibilidad de una neumonitis por hipersensibilidad. Los nódulos centrolobulillares derechos descritos pueden corresponder a impactación mucosa o un proceso infeccioso de la vía aérea distal intercurrente.